TC DE TÓRAX

HALLAZGOS:
Examen técnicamente adecuado, con buena opacificación de arteria pulmonar y sus ramas. Defectos de llene centrales en ramas para el segmento anterior del lóbulo superior derecho y subsegmentarias del lóbulo inferior derecho compatibles con trombos. Tronco de la arteria pulmonar mide 27 mm de diámetro. Cámaras cardíacas de tamaño conservado, con relación VD/VI menor a uno. Engrosamiento parietal del VI. Prótesis válvular aórtica. Calcificaciones en arterias coronarias. Aorta de calibre conservado, con múltiples placas de ateroma de predominio hipodenso en aorta, con superficie irregular en la porción descendente. Linfonodos periesofágicos derechos y paraaórticos de hasta 9 mm. Árbol traqueobronquial principal permeable. Pulmones hipoventilados. Condensación y atelectasia bibasal. Foco de relleno alveolar periférico en lóbulo superior izquierdo. Derrame pleural bilateral mayor a izquierda de escasa cuantía. Mínimo neumotórax apical bilateral. Mínimo neumomediastino. Moderado enfisema de partes blandas en pared toracoabdominal y región cervical. Sonda enteral con extremo distal en abdomen. Suturas metálicas esternales continuas. Electrodos epicárdicos.

IMPRESIÓN:
Tromboembolía pulmonar segmentaria y subsegmentaria derecha sin signos de sobrecarga ventricular. Condensación y atelectasia bibasal. Derrame pleural bilateral leve. Mínimos neumotórax apical bilateral y neumomediastino. Hipertrofia ventricular izquierda. Moderado enfisema de partes blandas toracoabdominal y cervical. Ateromatosis aórtica y coronaria.